Tomografía computada de tórax
Hallazgos: Se obtiene contraste adecuado de la arteria pulmonar y sus ramas. El tronco de la arteria pulmonar se observa dilatado (34 mm). No se observa defectos de llenado sugerentes de trombo. No se observa imágenes de estenosis de las arterias pulmonares. Cámaras cardíacas de tamaño normal. Relación VD/VI menor a 1. La vena pulmonar superior derecho drena en el cayado de la vena ácigos. Opacidades pulmonares en vidrio esmerilado, asociadas a reticulo intralobulillar con bronquiolectasias por tracción. Imágenes de aspecto residual en el segmento posterior del LSD.
Impresión diagnóstica: Signos compatibles con hipertensión pulmonar, sin imágenes sugerentes de tromboembolismo pulmonar cronico. Drenaje venoso anómalo parcial. Enfermedad pulmonar difusa con escasos elementos de fibrosis.